Tomografía computada de tórax

Antecedentes: Tumor renal izquierdo. No se dispone de estudios previos. Hallazgos Árbol traqueo bronquial principal permeable, con algunas secreciones en tráquea y bronquio principal derecho, paredes bronquiales engrosadas. No se observan imágenes de condensación. Pequeño nódulo de 2 en segmento apicoposterior del lóbulo superior izquierdo (imagen 89). Nódulos subpleurales poligonales de entre 4 y 5 mm en segmento basal lateral (imagen 279) y basal posterior (imagen 329) del LII, con aspecto de linfonodos intrapulmonares. Leve enfisema pulmonar paraseptal. Superficies pleurales y pericardio sin alteraciones Corazón de tamaño normal. Grandes vasos mediastínicos permeables, de calibre y trayecto conservados. No se observan linfonodos hiliares ni mediastínicos aumentados de tamaño. Espondilosis y patología degenerativa discal multisegmentaria, caracterizada por múltiples quistes subcondrales y fenómenos de vacío. No se observa lesiones óseas destructivas. Pequeña hernia hiatal por deslizamiento. Esófago levemente dilatado, con contenido líquido en su interior.

Impresión diagnóstica:
Muy pequeño nódulo pulmonar apical izquierdo, inespecífico. Leve enfisema pulmonar.